INFORME DE TC DE TÓRAX
DESCRIPCIÓN DE HALLAZGOS: Vía aérea principal permeable. Leve engrosamiento bronquial bilateral, de predominio en ambas bases pulmonares, con algunas imágenes de impactación mucosa en bronquios subsegmentarios basales izquierdos. Opacidades en vidrio esmerilado bibasales, de leve predominio a izquierda, que impresionan secundarias a disminución de volumen de ambas bases pulmonares. Nódulo sólido de 4 mm en el segmento superior del lóbulo inferior derecho, de naturaleza indeterminada. No observa derrame pleural ni pericárdico. Corazón de tamaño normal. Ateromatosis coronaria calcificada. Calcificación válvula aórtica. Grandes vasos mediastínicos de calibre conservado. Placas marginales calcificadas en arco aórtico y aorta ascendente. Linfonodos calcificados hiliares izquierdos y subcarinales. Cambios degenerativos multisegmentarios de la columna dorsal y calcificación parcial del ligamento longitudinal anterior. Aumento de la cifosis dorsal. Hernia hiatal por deslizamiento con ascenso del fondo gástrico de 7 cm.
IMPRESIÓN DIAGNÓSTICA: Examen sin evidencia de lesión traumática torácica. Opacidades en vidrio esmerilado bibasales que impresionan en el contexto de disminución de volumen pulmonar. Hernia hiatal. Ateromatosis aortocoronaria calcificada.